TC DE TÓRAX

DESCRIPCIÓN DE HALLAZGOS:
Árbol tráqueo-bronquial principal permeable. Pulmones bien insuflados, sin imágenes de condensación. No se observa nódulos pulmonares sospechosos. Pequeño nódulo de 2 mm paracisural derecho (imagen 82) de aspecto no agresivo. Grandes vasos mediastínicos de trayecto y calibre normal. No se observa derrame pleural ni derrame pericárdico. No se observa linfonodos mediastínicos aumentados de tamaño. Corazón de tamaño normal. Pequeños nódulos tiroideos hipodensos bilaterales, el mayor de ellos mide 5 mm a izquierda. Esqueleto torácico sin lesiones infiltrativas. Secuelas de fractura clavicular derecha. Hernia diafragmática posterior derecha con contenido adiposo.

IMPRESIÓN:
Sin evidencias de diseminación secundaria. Nódulos tiroideos bilaterales.